Hallazgos: Árbol tráqueo bronquial principal permeable. Pulmones adecuadamente insuflados sin imágenes de condensación ni nódulos sospechosos. Superficies pleurales y pericardio sin alteraciones. Corazón de tamaño normal. Grandes vasos mediastínicos de trayecto y calibre normales. Linfonodo prevascular de 10 mm, sin cambios con respecto a estudio previo. Restantes linfonodos mediastínicos de tamaño normal. Cambios degenerativos a nivel de la columna dorsal, sin evidencia lesiones óseas traumáticas ni destructivas. Hígado de forma y tamaño conservados. Sin lesiones focales evidentes. Clips quirúrgicos en lecho vesicular.
Impresión diagnóstica: Adenopatía mediastínica inespecífica, sin cambios.